INFORME DE TC DE TÓRAX
HALLAZGOS: Árbol traqueo-bronquial principal permeable. Pulmones adecuadamente insuflados, sin imágenes de condensación ni nódulos. Superficies pleurales y pericardio sin alteraciones. Corazón de tamaño normal. Grandes vasos mediastínicos de trayecto y calibre normales. No se observan linfonodos mediastínicos aumentados de tamaño. Esqueleto torácico sin lesiones. En cortes superiores de abdomen se observan calculos de hasta 10mm en vesícula biliar y dos pequeños cálculos menores de 2mm en seno renal derecho, no obstructivos.
IMPRESIÓN: Coelitiasis. Nefrolitiasis derecha.